Tomografía computada de tórax
Hallazgos: Vía aérea principal permeable. Secreciones en la tráquea. Extensas opacidades en vidrio esmerilado peribroncovasculares y algunas periféricas pulmonares bilaterales, con mayor compromiso a derecha, donde son confluentes y asociadas a engrosamiento septal, constituyendo un patrón "en empedrado". Esto se asocia a focos de relleno alveolar periféricos cavitados en los lóbulos superiores, lóbulo medio, língula y lóbulos inferiores. Los lóbulos inferiores presentan grandes cavitaciones, las que impresionan comunicadas con los espacios pleurales. Leve derrame pleural bilateral. Neumotórax derecho leve. Tubo de drenaje pleural derecho con extremo distal en la región posteroapical del espacio pleural. Grandes vasos mediastínicos permeables y de calibre normal. Corazón de tamaño normal. Leve derrame pericárdico. No se observa adenopatías mediastínicas. Algunos linfonodos hiliares derechos aumentados de tamaño hasta 12 mm, de centro hipodenso, de aspectonecrótico. Enfisema de partes blandas de la pared toracoabdominal derecha. No se observa lesiones óseas destructivas.
Impresión diagnóstica: Extensa neumonía multifocal bilateral necrotizante, según lo descrito. Leve derrame pleural bilateral y leve derrame pericárdico. Leve neumotórax derecho. Adenopatías hiliares derechas.